TOMOGRAFÍA COMPUTADA DE TÓRAX
HALLAZGOS: Tráquea y bronquios principales permeables. Se observan numerosos nódulos en ambos campos pulmonares, algunos que impresionan como linfonodos, de forma poligonal el mayor de ellos de 5 mm, otros calcificados benignos, y otros, de características indeterminadas. Existen al menos 11 nódulos en hemicampo derecho, el mayor de ellos de 7mm, ubicado en LID, y existen al menos 3 nódulos en hemicampo izquierdo, el mayor de ellos en 5 mm, ubicado en LII. Grandes vasos mediastínicos de trayecto y calibre normal. No se observa derrame pleural. No se observa linfonodos mediastínicos aumentados de tamaño. Corazón de tamaño normal.
IMPRESIÓN: Nódulos pulmonares bilaterales con características descritas.